TC de tórax

Descripción de hallazgos:
Árbol traqueo-bronquial principal permeable. Pulmones sin imágenes de condensación, con algunos fenómenos hipoventilatorios en los segmentos basales posteriores de los lóbulos inferiores. Nódulo pulmonar sólido de 3 mm en el segmento apicoposterior del lóbulo superior izquierdo (imagen 120). Nódulo pulmonar sólido de 2 mm en el segmento anterior del lóbulo superior derecho (imagen 77). Superficies pleurales y pericardio sin alteraciones. Corazón de tamaño normal. Grandes vasos mediastínicos permeables y de trayecto normal. Tronco de la arteria pulmonar aumentado de calibre, mide 32 mm. Aorta tortuosa, con múltiples placas de ateroma y también en vasos supraaórticos. No se observan linfonodos mediastínicos aumentados de tamaño. Esqueleto torácico sin lesiones. Hernia hiatal, con ascenso del fondo y parte del cuerpo gástrico al hemitórax izquierdo, lo que es compatible con la imagen condensante con centro radiolúcido retrocardíaca izquierda visible en radiografía reciente.

Impresión diagnóstica:
Leve dilatación del tronco arteria pulmonar, hallazgo sugerente de hipertensión pulmonar. Ateromatosis aórtica y de vasos supraaórticos. Hernia hiatal. Nódulos pulmonares sólidos, indeterminados.